TC de tórax
Hallazgos: Engrosamiento parietal traqueal y bronquial difuso, con respeto de la membrana traqueal posterior, con áreas de estenosis y calcificaciones parietales, sin cambios significativos. Signos de lobectomía superior derecha. Engrosamiento pleuropulmonar asociado a bronquielectasias por tracción en lóbulo inferior derecho, sugerentes de cambios post actínicos, sin cambios. Persisten nódulos de base pleural de 4 mm en el segmento superior y basal posterior del lóbulo inferior derecho (imagen 119 y 171). No se observa derrame pleural ni pericárdico. Corazón de tamaño normal. Grandes vasos mediastínicos de calibre y trayecto conservados, permeables. Ateromatosis cálcica aórtica. No se identifica adenopatías mediastínicas ni hiliares. Reservorio de quimioterapia en pared torácica superior izquierda, con catéter con extremo distal en vena cava superior. Esclerosis en cuerpo y elementos posteriores de la vértebra C7, sin cambios.
Impresión: Pequeños nódulos pulmonares del lóbulo inferior derecho sin cambios. Cambios post actínicos en el lóbulo inferior derecho. Enfermedad difusa de la vía aérea principal, estable. Ateromatosis cálcica aórtica. Esclerosis de C7 compatible con metástasis, sin cambios.